HALLAZGOS: Tráquea y bronquios principales permeables, sin lesiones endoluminales. Al igual que en estudio previo son visibles múltiples nódulos pulmonares, de predominio en la base izquierda, que no han variado significativamente. Placas pleurales calcificadas a derecha sin variación. No observo nuevas opacidades pulmonares que sugieran neumonía. Enfisema pulmonar, estable. Opacidades parenquimatosa retráctiles y con calcificaciones en ambos lóbulos superiores. No hay adenopatías mediastínicas. Corazón de tamaño normal, alambre de sutura esternal. Vía venosa subclavia izquierda a través de vena cava superior izquierda persistente, con su extremo distal a nivel de la gran vena cardíaca. No observo derrame pleural. No observo neumotórax.
IMPRESIÓN DIAGNÓSTICA: Múltiples nódulos pulmonares sin variación. Moderado enfisema pulmonar. No observo focos de consolidación parenquimatosa pulmonar. Resto del estudio sin variación significativa.